INFORME DE TC DE TÓRAX
HALLAZGOS: Tráquea y bronquios principales permeables. Cambios postquirúrgicos de lobectomía media. No se observa imágenes de condensación. Persiste el nódulo sólido de 9.1 mm en el segmento basal posterior del lóbulo inferior derecho (imagen 202), con un volumen de 0,386 cc, de mayor tamaño respecto a estudio previo (volumen previo de 0,227 cc). No se identifica derrame pleural ni neumotórax Corazón de tamaño normal. No hay presencia de derrame pericárdico. Calibre filiforme de las venas braquiocefálica derecha y cava superior, posiblemente por secuelas de trombosis. No se observan adenopatías hiliares, mediastínicas ni axilares. Esqueleto visible sin lesiones traumáticas ni destructivas. Focos escleróticos en cuerpo esternal, sin cambios Reservorio de quimioterapia en región pectoral derecha, con extremo distal de su catéter en vena cava superior. Hígado con disminución difusa de su densidad compatible con esteatosis e imagen nodular isodensa de 15 mm en el segmento VIII, sin cambios.
IMPRESIÓN: Nódulo pulmonar en el LID, de mayor tamaño.